Tomografía computada de tórax
Descripción de hallazgos: Aorta torácica de calibre y trayecto conservados en todos sus segmentos. Pequeñas placas ateromatosas calcificadas en arco de la aorta. Segmento Medida (mm) Anillo valvular aórtico 24 x 18 Porción sinusal 28 x 29 x 31 Unión sino-tubular 28 x 29 Aorta ascendente proximal 32 x 32 Arco aórtico distal 26 x 27 Istmo 25 x 24 Aorta descendente 23 x 23 Tronco de la arteria pulmonar de 21 mm de diámetro. Corazón de tamaño normal. No se observan adenopatías mediastínicas. Pericardio sin alteraciones. No se observa derrame pleural. Engrosamiento nodular parcialmente calcificado para mediastínico derecho en lóbulo medio. Árbol traqueo-bronquial principal permeable. Pulmones adecuadamente insuflados, sin imágenes de condensación ni nódulos sospechosos. Nódulo paracisural izquierdo, poligonal, con el aspecto de un linfonodo pulmonar. Pequeñas bandas atelectásicas bibasales. Esqueleto torácico sin lesiones destructivas ni infiltrativas.
Impresión: Leve ateromatosis aórtica.